Informe de TC de tórax

Hallazgos:
Vía aérea principal permeable. Engrosamiento difuso de las paredes bronquiales. No se observa focos de condensación. Ha aparecido un nódulo sólido peribroncovascular de 13 mm con una pequeña cavitación en el segmento medial del lóbulo medio. Nódulo sólido subpleural en la língula de 8 mm (imagen 67, serie 3), que previamente medía 4 mm. Pequeño nódulo subpleural del segmento basal lateral del lóbulo inferior izquierdo, sin cambios. Ya no son visibles los pequeños nódulos de la cisura menor derecha y del segmento basal posterior del lóbulo inferior izquierdo. No se observa derrame pleural. Superficie pleural lisa. Grandes vasos mediastínicos permeables y de calibre normal. Corazón de tamaño normal. No se observa derrame pericárdico. No se observaron adenopatías. Algunos linfonodos periesofágicose de hasta 6 mm, sin cambios. Disminución de tamaño del tejido con densidad de partes blandas paravertebral derecho bajo, mide 4 mm de espesor versus 5 mm. Pequeña hernia hiatal por deslizamiento. Catéter con extremo distal en vena cava superior. No se observa lesiones óseas destructivas. Aumento de tamaño difuso de la glándula tiroides, con muy pequeños nódulos hipodensos.

Impresión diagnóstica:
Aparición de un nódulo pulmonar en el lóbulo medio y aumento de tamaño un nódulo lingular. Bocio.